TC de tórax
Hallazgos: Examen muy limitado por artefacto de movimiento respiratorio. Traquea y bronquios principales permeables. Los pulmones demuestran moderado enfisema, asociado a un patrón de panalización cortical que predomina en lóbulos inferiores especialmente a derecha, lo cual no ha variado. Nódulo alargado intracisural a izquierda, de aproximadamente 1 cm, sin variaciones significativas respecto a estudio previo (imagen 74). Aorta torácica elongada. Extensa calcificación de la aorta y las arterias coronarias y puentes aortocoronarios. Corazón aumentado de tamaño, con trazas de metaplasia adiposa miocárdica. Discreta dilatación esofágica.
Impresión: Nódulo pulmonar izquierdo sugerente de linfonodo intrapulmonar, que no ha variado. Moderado enfisema asociado a fibrosis pulmonar de tipo UIP, que ha permanecido estable. Cardiopatía coronaria operada.